Informe de TC de tórax

Hallazgos:
Árbol traqueo-bronquial principal permeable. Persisten sin variaciones los nódulos parcialmente calcificados del LSD (imagen 83) y del LM (imagen 197), uno de 2mm en LSI (imagen 168) y otro en segmento superior del LII en la cisura oblicua de 2 mm (imagen 114). Han aparecido múltiples nódulos pulmonares bilaterales de distribución aleatoria, a modo de ejemplo, el de mayor tamaño en el lóbulo superior derecho de 6 mm (imagen 221), de 6 mm en segmento apicoposterior del lóbulo superior izquierdo (imagen 142), de 5 mm en segmento superior del lóbulo inferior derecho (imagen 225) y de 7 mm en segmento basal posterior del lóbulo inferior izquierdo (imagen 249). Superficies pleurales sin alteraciones. Corazón de tamaño normal. Leve derrame pericárdico. Ateromatosis cálcica coronaria. Grandes vasos mediastínicos de trayecto y calibre normal. Ateromatosis cálcica de la aorta y troncos supraaórticos. No se observan linfonodos mediastínicos aumentados de tamaño. Esqueleto torácico sin lesiones traumáticas ni destructivas.

Impresión:
Aparición de nódulos pulmonares bilaterales compatibles con implantes secundarios.